TC DE TÓRAX

DESCRIPCIÓN DE HALLAZGOS:
Árbol traqueo-bronquial principal permeable. Leve engrosamiento bronquial bilateral. No se observan imágenes de condensación ni nódulos pulmonares sospechosos. Superficies pleurales normales, sin engrosamientos o derrame. Aorta torácica de trayecto y calibre conservado. El tronco de la arteria pulmonar de calibre normal, mide 24 mm. Corazón de tamaño normal. No se observan linfonodos mediastínicos aumentados de tamaño. Esqueleto torácico sin lesiones destructivas o infiltrativas. Tiroides aumentada de volumen, con nódulos hipodensos bilaterales, de hasta 10 mm.

IMPRESIÓN DIAGNÓSTICA:
Bocio nodular.